TC de tórax
Hallazgos: Se logra adecuado contraste a nivel de arteria pulmonar y ramas segmentarias. No se observan defectos de llene sugerentes de trombos. Arteria pulmonar a nivel de la bifurcación de calibre normal. Cámaras cardiacas de tamaño normal, sin desviación de septo y con relación VD/VI menor a 1. Árbol tráqueo-bronquial principal permeable. Grandes vasos mediastínicos de trayecto y calibre normal. Pulmones bien insuflados, sin imágenes de condensación ni nódulos. No se observa derrame pleural. No se observa linfonodos mediastínicos aumentados de tamaño. Pequeño foco de enostosis de 7 mm en cuerpo vertebral de T7 a izquierda. En cortes abdominales se observa imagen nodular con densidad de tejido adiposo y borde calcificado, de 18 x14mm en el ligamento gastrohepático, posiblemente apéndice epiploico migrado .
Impresión diagnóstica: Examen negativo para tromboembolismo pulmonar.